Antecedentes: Adenocarcinoma pulmonar en tratamiento. Se correlaciona con radiografía y tomografía previa del año 2017.
Descripción de hallazgos: Tráquea y bronquios permeables. Ha disminuido significativamente los nódulos pulmonares al comparar con estudios anteriores. La mayoría de las lesiones actualmente se observan como opacidades en vidrio esmerilado de contornos parcialmente delimitados y de menor tamaño que en estudios anteriores. Persiste una atelectasia y dilatación bronquial en el lóbulo medio. Se ha resuelto parcialmente el contorno nodular que se visualizaba a este nivel. No se observa derrame pleural. Aorta torácica y arteria pulmonar de calibre conservado. Aterosclerosis aórtica y coronaria. Corazón de tamaño normal. No se observan adenopatías hiliares o mediastínicas. Linfonodos cervicales inferiores y axilares normales. Estructura ósea sin lesiones destructivas o infiltrativas.
Impresión: Disminución significativa de los nódulos pulmonares bilaterales y el tamaño de la lesión pulmonar en el lóbulo medio. Atelectasia lóbulo medio.